Informe de TC de tórax

Descripción de hallazgos:
Árbol traqueo-bronquial principal permeable. Ha aparecido una opacidad nodular con microquistes de 12 mm en el segmento apical del lóbulo superior derecho peribroncovascular con un nódulo sólido excéntrico de 5 mm (imagen 159) y otro nódulo subsólido de 16 mm en el segmento lateral del lóbulo medio, con componente central sólido de 7 mm (imagen 234). Persiste engrosamiento intersticial subpleural de predominio en lóbulos inferiores y língula y en menor medida del lóbulo medio, asociado a escasas bronquiectasias por tracción, con leve progresión. No se observa panalización. No se identifica imágenes de condensación. Superficies pleurales y pericardio sin alteraciones. Corazón de tamaño normal. Grandes vasos mediastínicos de trayecto y calibre normales. No se observa linfonodos mediastínicos aumentados de tamaño. Espondilosis dorsal. Nódulos tiroideos bilaterales hipodensos.

Impresión diagnóstica:
Control de cáncer de amígdala con aparición de dos nódulos pulmonares derechos, indeterminados. Indispensable controlar. Signos de enfermedad pulmonar intersticial con patrón indeterminado, con leve progresión. Ateromatosis aórtica. Pequeños nódulos tiroideos.